Tomografía computada de tórax

Descripción de hallazgos:
Examen técnicamente adecuado, con buena opacificación de la arteria pulmonar y sus ramas. No se observan defectos de llene en el árbol arterial pulmonar compatibles con trombos. Tronco de la arteria pulmonar de 32 mm de diámetro. Aorta mide 49 mm. Cardiomegalia. Cámaras cardiacas de tamaño conservado, con relación VD/VI < 1. Grandes vasos mediastínicos sin alteraciones. No se observan linfonodos mediastínicos aumentados de tamaño. No se observa derrame pleural ni neumotórax. Árbol traqueo-bronquial principal permeable. Pulmones adecuadamente insuflados, área de vidrio esmerilado mal definida que contacta cisura mayor a nivel del segmento posterior del lóbulo superior. No se observa nódulos mayores a 6 mm. Esqueleto torácico con cambios degenerativos.

Impresión:
Examen negativo para TEP. Foco inflamatorio infeccioso en el lóbulo superior derecho. Dilatación del tronco pulmonar. Cardiomegalia.